Informe de TC de tórax

Hallazgos:
Examen técnicamente limitado por falta de adecuada insuflación. Se logra adecuado contraste a nivel de arteria pulmonar y ramas segmentarias. No se identifican defectos de llene sugerentes de trombos en ramas principales. No se observa captación de contraste de la rama para el segmento basal lateral derecho, esto puede estar en contexto de trombosis segmentaria o bien a retardo en la captación del contraste. Se asocia a la presencia de una opacidad pulmonar periférica en el segmento basal lateral, de morfología en cuneiforme, que puede corresponder a un área de infarto pulmonar. Foco de condensación del segmento superior del lóbulo inferior izquierdo. Bandas atelectasicas basales izquierdas. Arteria pulmonar a nivel de la bifurcación aumentada de calibre, mide 33 mm, con aumento de la relación aortopulmonar y mayor calibre de vasos pulmonares a nivel central y menor diámetro hacia la periferia. Cámara cardiaca derecha impresiona levemente aumentada de tamaño, con relación VD/VI igual a 1, sin desviación de septo. Árbol tráqueo-bronquial principal permeable. Severa ateromatosis aortocoronaria. Leve derrame pleural bilateral. No se observa linfonodos mediastínicos aumentados de tamaño. Aumento de volumen paralaringeo derecho de 21 x 13 mm, de dificil caracterización en este estudio contrastado para protocolo TEP.

Impresión diagnóstica:
Alguinos signos de hipertensión pulmonar y de posible sobrecarga ventricular. Los hallazgos descritos en relación a rama arterial pulmonar para el segmento basal lateral derecho pueden corresponder a trombosis o retardo en captación del contraste, se sugiere control con adquisiciones tardías del medio de contraste. Foco de condensación del segmento superior del lóbulo inferior izquierdo y foco basal lateral derecho, este ultimo puede corresponder a foco de infarto. Leve derrame pleural bilateral. Severa ateromatosis aortocoronaria. Aumento de volumen paralaringeo derecho de naturaleza indeterminada.